TC de tórax

Hallazgos:
Árbol traqueo bronquial principal permeable. Permanecen múltiples nódulos pulmonares bilaterales, el de mayor tamaño basal, lateral del lóbulo inferior derecho, permanece de igual tamaño que en estudio previo, 1,2 cm. Otro nódulo de 8 mm adosado a la pleura en el segmento lateral del lóbulo medio, tampoco ha cambiado de tamaño. No se observa nuevos nódulos pulmonares. Las lesiones secundarias costales asociada a aumento de partes blandas permanece sin variación. La adenopatía de la región aorto pulmonar no ha variado significativamente, presenta un diámetro corto de 18 mm. También persisten adenopatías de la región subcarinal. No observo derrame pleural ni pericárdico.

Impresión:
Control de neoplasia diseminada, asociada a compromiso nodal mediastínico, óseo y múltiples nódulos pulmonares, que no han variado significativamente en comparación con estudio previo.